Informe de TC de tórax

Hallazgos:
Estudio limitado parcialmente por artefacto de movimiento. Tráquea y bronquios principales permeables. Engrosamiento bronquial difuso. No se observan imágenes de condensación. Escasas opacidades reticulares bibasales, inespecíficas. Opacidades parenquimatosas en segmentos posteriores de ambos lóbulos inferiores y opacidad nodular subpleural basal izquierda de 9mm, que pudieran ser por fenómenos hipoventilatorios. No se identifican otros nódulos pulmonares mayores 5 mm. Pericardio sin alteraciones. No se observa derrame pleural. Corazón de tamaño normal. Grandes vasos mediastínicos de calibre y trayecto conservado. Esqueleto torácico sin lesiones de aspecto destructivo ni infiltrativo. Calcificaciones gruesas en cartílagos costales anteriores. Cambios de aspecto edematoso del las partes blandas de la pared torácica.

Impresión diagnóstica:
Escaso retículo bibasal, inespecífico. Cambios edematosos de las partes blandas de la pared torácica.